TC de tórax

Descripción de hallazgos:
Árbol tráqueo bronquial principal permeable. Bronquio traqueal para el segmento apical del lóbulo superior derecho, como variante anatómica. Moderado enfisema centrolobulillar y paraseptal, con bula apical derecha de 13 mm, sin cambios. No se identifica imágenes de condensación. Pequeñas opacidades nodulares peribronquiolares en vidrio esmerilado de hasta 3 mm en el segmento apical del lóbulo superior derecho (imagen 57) y segmento apicoposterior del lóbulo superior izquierdo (imagen 96). Se ha resuelto un nódulo del segmento apicoposterior de lóbulo superior izquierdo. Material de sutura y cambios cicatriciales pleuroparenquimatosos en la base pulmonar izquierda. No hay presencia de derrame pleural. Pequeños nódulos adyacentes a la superficie pleural bilaterales calcificados. No se observa adenopatías hiliares o mediastínicas. Corazón de tamaño normal, con calcificaciones coronarias. Ateromatosis calcificada aórtica, tronco arterial braquiocefálico y origen de arteria subclavia izquierda. No se observa lesiones óseas traumáticas ni destructivas en el esqueleto torácico.

Impresión:
Aparición de en las opacidades nodulares en lóbulos superiores, inespecíficas, pudieran ser de origen inflamatorio. Moderado enfisema pulmonar. Ateromatosis aórtica y coronaria.